INFORME DE TC DE TÓRAX
HALLAZGOS: Árbol tráqueo-bronquial principal permeable. Grandes vasos mediastínicos de trayecto y calibre normal. Pulmones bien insuflados, sin imágenes de condensación. Se observan dos nódulos, uno de 6 mm de diámetro en el segmento apicoposterior del LSI y otro de 9 mm en el segmento posterior del LSD, con aspecto de granulomas, parcialmente calcificados. Densidades reticulares, con áreas de vidrio esmerilado y bronquilectasias por tracción de predominio periférico basal. Se observan también áreas de atrapamiento aéreo. No se observa derrame pleural. No se identifica patron de panal. Linfonodos mediastínicos menores de 10 mm. Corazón de tamaño normal. Hernia hiatal. Bocio,
IMPRESIÓN: Signos de enfermedad pulmonar intersticial EPD con escasos elementos de fibrosis, sin características de UIP. En el diagnóstico diferencial cabe mencionar una Neumonitis por Hipersensibilidad crónica y NSIP. Dado los hallazgos de leve fibrosis posterior puede también mencionarse una neumopatía por reflujo. Hernia hiatal.